Hallazgos:
Vía aérea principal permeable. Bronquio para el segmento apical del lóbulo superior derecho con origen proximal en el bronquio fuente derecho, como variante. Lóbulo medio hipoplásico y cisura mayor derecha incompleta. Casi se ha resuelto la opacidad en vidrio esmerilado en el segmento apical de lóbulo superior derecho. Las restantes opacidades del segmento apicoposterior prácticamente ya no son visibles. También ha disminuido significativamente el retículo subpleural periférico del lóbulo inferior derecho, el cual en prono es muy escaso. No han aparecido focos de condensación. Han aparecido pequeños nódulos pulmonares sólidos (al menos tres) de hasta 4mm, p.ej. en el lóbulo superior izquierdo (imagen 87), língula (imagen 125,) y en lóbulo medio (141). Corazón de tamaño normal. Pericardio fino, sin derrame. Superficies pleurales sin alteraciones. Vasos mediastínicos de calibre conservado. Tronco de la arteria pulmonar de 25 mm. Placas de ateroma no calcificadas en aorta descendente, sin cambios. No han aparecido adenopatías mediastínicas ni hiliares. Acuñamiento anterior del cuerpo vertebral de T6, sin cambios. No han aparecido lesiones de aspecto agresivo en esqueleto óseo torácico. Reservorio de quimioterapia pectoral derecho con extremo del catéter en vena cava superior. Nódulo hipodenso tiroideo derecho, estable

Impresión:
Han aparecido escasos nódulos pulmonares sólidos, de naturaleza indeterminada. Resolución casi completa de los focos en vidrio esmerilado del lóbulo superior derecho e izquierdo que se controlan. Disminución significativa del fino retículo subpleural basal derecho.